Tomografía computada de tórax
Hallazgos: Tráquea y bronquios principales permeables. Material hipodenso ocupando parcialmente la luz del bronquio derecho a nivel de su origen, posiblemente sin lesiones. Nódulo espiculado de 22m en el LSD. Otros nódulos aplanados de 5mm en el LM (imagen 79), 4 mm en la cisura menor (imagen 91) y 3 mm en la lingula (imagen 96). Opacidades en vidrio esmerilado parcheadas bilaterales de predominio periférico. Atelectasias pasivas bibasales. Moderado derrame pleural bilateral con componente cisural, mayor a derecha. Tronco de la arteria pulmonar de diámetro levemente aumentado, mide 31mm. Resto de vasos mediastínicos de calibre y disposición habitual. Placas de ateroma calcificadas aorticas, coronarias y de vasos supra aórticos. Corazón de tamaño normal. Electrodos de monitorización pericárdico sub xifoideo con cuso epicárdico izquierdo y extremo adyacente a la aurícula derecha. No se observa derrame pericardico. Adenopatías paratraqueal inferior derecha y subcarinales de hasta 13 mm Se identifican lesiones escleróticas del cuerpo vertebral de D10 y D12 y una lesión lítica del quinto arco costal posterior
Impresión: Opacidad focal espiculada en LSD, que puede corresponder a implante, si bien no se puede descartar origen inflamatorio infeccioso. Pequeños nódulos pulmonares indeterminados bilaterales. Lesiones óseas compatible con implante. Moderado derrame pleural bilateral mayor a derecha. Dilatación de la arteria pulmonar, sugerente de hipertensión pulmonar. Ateromatosis cálcica de aorta torácica, coronarias y troncos supraaroticos.